TOMOGRAFÍA COMPUTADA DE TÓRAX

HALLAZGOS:
Árbol traqueo-bronquial principal permeable. No se identifican focos de condensación ni nódulos de carácter sospechoso. Resolución parcial de los nódulos centrolobulillares y de las opacidades en vidrio esmerilado en los segmentos basales posteriores de los lóbulos inferiores, persistiendo algunos a derecha. Bandas atelectásicas subsegmentarias en la língula, lóbulo medio y en lóbulo inferior derecho. Superficies pleurales y pericardio sin alteraciones. Corazón de tamaño normal. Grandes vasos mediastínicos de trayecto y calibre normales. No se observa linfonodos mediastínicos aumentados de tamaño. Esqueleto torácico sin lesiones traumáticas ni infiltrativas evidentes.

IMPRESIÓN DIAGNÓSTICA:
Resolución parcial de los signos de bronquiolitis infecciosa en los lóbulos inferiores, de predominio derecho.